Descripción de hallazgos:
Árbol traqueo-bronquial principal permeable. Pequeño traqueocele posterolateral derecho de 4 mm con contenido aéreo. Pulmones adecuadamente insuflados, sin imágenes de condensación. Opacidades en vidrio esmerilado parcheadas confluentes y engrosamiento del intersticio interlobulillar bilaterales, de predominio a derecha, con engrosamiento difuso de las paredes bronquiales y de la cisura mayor derecha. No se identifican nódulos sospechosos. Superficies pleurales y pericardio sin alteraciones. Corazón de tamaño normal. Grandes vasos mediastínicos de trayecto y calibre normales. Ateromatosis aórtica. No se observan linfonodos mediastínicos aumentados de tamaño. Linfonodos hiliares derechos de hasta 11 mm. Esqueleto torácico sin lesiones traumáticas ni infiltrativas evidentes. Hernia de Bochdalek izquierda con contenido adiposo, sin signos de complicación.

Impresión diagnóstica:
Opacidades pulmonares bilaterales con engrosamiento del intersticio interlobulillar, engrosamiento difuso de la paredes bronquiales y linfonodos hiliares derechos que impresionan de etiología inflamatoria - Infecciosa como primera posibilidad diagnóstica. Ateromatosis aórtica.